Tomografía computada de tórax

Hallazgos:
Examen técnicamente adecuado, con buena opacificación de la arteria pulmonar y sus ramas. No se observan defectos de llene en el árbol arterial pulmonar compatibles con trombos. Tronco de la arteria pulmonar de 25 mm de diámetro. Cámaras cardiacas de tamaño conservado, con relación VD/VI < 1. Grandes vasos mediastínicos sin alteraciones. No se observan linfonodos mediastínicos aumentados de tamaño. Superficies pleurales y pericardio sin alteraciones. Árbol traqueo-bronquial principal permeable. Discreto engrosamiento de las paredes bronquiales, destacando bronquiectasias y bronquiolectasias por tracción en el segmento inferior de la língula y medial del lóbulo medio, con tapones mucosos. Opacidades en vidrio esmerilado nodulares centrolobulillares hacia el segmento apical del lóbulo superior izquierdo, língula y segmento superior del lóbulo inferior izquierdo, en estos últimos con patrón de árbol en brote. No se observan focos de condensación ni cavitaciones. Atelectasias subsegmentarias en el lóbulo medio, língula y lóbulo inferior izquierdo. Esqueleto torácico sin lesiones traumáticas ni infiltrativas evidentes.

Impresión diagnóstica:
Examen sin evidencias de tromboembolismo pulmonar. Bronquiectasias y bronquiolectasias por tracción en la língula y lóbulo medio, secuelares. Focos de bronquiolitis en el lóbulo superior e inferior izquierdos, que pueden estar en el contexto de un proceso inflamatorio - Infeccioso. Considerar TBC dentro los diagnósticos diferenciales.